TC de tórax
Descripción de hallazgos: Árbol traqueo-bronquial principal permeable. Nódulos sólidos en el lóbulo superior izquierdo, sin cambios , el mayor de 7 mm Escaso enfisema. No se observa derrame pleural. Corazón de tamaño normal. Grandes vasos mediastínicos de trayecto y calibre normal. Ateromatosis aortica No se observa linfonodos mediastínicos aumentados de tamaño. No se evidencian lesiones oseas destructivas. Hernia hiatal por deslizamiento
Impresión: Nódulos sólidos del LSI benignos (más de dos años estables en tamaño). Enfisema paraseptal Ateromatosis aortica Hernia hiatal